Tomografía computada de tórax

Hallazgos:
Artefacto de movimiento respiratorio/cardíaco, que limita la evaluación. Se logra buena opacificación de la arteria pulmonar y sus ramas. Se observan defectos de llene hipodensos, centrales, compatibles con trombos, en las siguientes ramas de la arteria pulmonar: - Rama para el segmento lateral del lóbulo medio - Ramas para los segmentos basal posterior, basal lateral y basal medial del lóbulo inferior derecho. - Ramas para los segmentos basal anteromedial y basal lateral del lóbulo inferior izquierdo, y ramas subsegmentarias de éstas. - Una rama subsegmentaria para el segmento superior del lóbulo inferior izquierdo. - Ramas para los segmentos lingular superior e inferior y ramas subsegmentarias. Tronco de la arteria pulmonar de 23.5 mm de diámetro. Cámaras cardiacas de tamaño conservado, con relación VD/VI < 1 (valor de 0,8). Placas de ateromas calcificadas en las arterias coronarias. No se observa derrame pericárdico. Como variante anatómica se identifica un origen bovino de la arteria carótida común izquierda. Extensa ateromatosis de aorta y de troncos supraaórticos, con placas predominantemente hipodensas y otras calcificadas. Aumento de calibre de las arterias bronquiales. El resto de los grandes vasos mediastínicos sin alteraciones. No se observan linfonodos mediastínicos aumentados de tamaño. Tiroides aumentada de tamaño y heterogénea, con al menos dos nódulos hipodensos, heterogéneos, uno de 16 mm y otro de 27 mm. No se observa derrame pleural. Árbol traqueo-bronquial principal permeable. Pulmones regularmente insuflados. Atelectasias subsegmentarias en los segmentos basales de ambos lóbulos inferiores. Densidad focal en vidrio esmerilado en el segmento apical del lóbulo superior derecho. Cambios degenerativos de la columna dorso-lumbar.

Impresión:
Signos de tromboembolismo pulmonar bilateral multisegmentario, según lo descrito. Desarrollo de circulación colateral bronquial bilateral, que puede estar en contexto de tromboembolismo pulmonar crónico. Ateromatosis aórtica, con extensión a troncos supraaórticos y en arterias coronarias. Nódulos tiroideos. Se sugiere estudio dirigido con ecografía. Se informa de los hallazgos en forma verbal al servicio donde se encuentra hospitalizada la paciente (Se habla con [NOMBRE]) a las 18 hrs.